Hallazgos:
Vía aérea principal permeable. No se observa imágenes de condensación ni nódulos pulmonares mayores de 4 mm. Pequeña calcificación nodular pleural basal posterior derecha en 5 mm, inespecífica. Corazón de tamaño normal. Pericardio sin alteraciones. Grandes vasos mediastínicos e hiliares de trayecto y calibre conservado. Placas de ateroma calcificadas en aorta descendente, troncos supraaórticos y arterias coronarias. Múltiples linfonodos mediastínicos, el de mayor tamaño paratraqueal izquierdo mide 10 mm. Espondilosis dorsal. Leve acuñamiento anterior de los cuerpos vertebral de T7 y T8. Esqueleto torácico sin evidencias de lesiones infiltrativas.

Impresión:
Ateromatosis aórtica, de troncos supraaórticos y arterias coronarias.